Tomografía computada de tórax
Hallazgos: Árbol traqueo-bronquial principal permeable. En el segmento basal anteromedial del lóbulo inferior izquierdo se identifican algunas imágenes tubulares serpinginosas, de base subpleural, que impresiona realza con el contraste. No se observan nódulos mayores de 6 mm. Bandas atelectásicas bilaterales en el segmento apical y posterior del lóbulo superior derecho, en el segmento medial del lóbulo medio, segmento basal posterior y lateral del lóbulo inferior derecho, en el segmento basal lateral del lóbulo inferior izquierdo. Superficies pleurales y pericardio sin alteraciones. Corazón de tamaño normal. Grandes vasos mediastínicos de trayecto y calibre normales. No se observan linfonodos mediastínicos aumentados de tamaño. Espondilosis dorsal. Esqueleto torácico sin lesiones esta parecido.
Impresión: Imágenes tubulares en el segmento basal anteromedial del lóbulo inferior izquierdo de aspecto vascular. Considerar origen secuelar postquierúrgico. Bandas atelectásicas bilaterales.